Hallazgos: Tráquea y bronquios de calibre normal, permeable. No se observan imagen de condensación. Nódulo sólido de 3 mm en segmento basal posterior del lóbulo inferior izquierdo (imagen 204) que no ha variado de tamaño respecto del control previo. No se han agregado nuevas lesiones nodulares de aspecto sospechoso. Bandas atelectásicas basal derecha y hernia bochdalek izquierda, sin variación. Superficies pleurales y pericardio sin alteraciones. Corazón de tamaño normal. Grandes vasos mediastínicos de calibre y trayecto conservado. Ateromatosis aórtica sin variación. Catéter venoso yugular derecho con extremo distal en vena cava superior. No se han agregado adenopatías en mediastino. Pequeña hernia hiatal sin cambios. Esqueleto torácico sin lesiones agresivas evidentes.
Impresión: Pequeño nódulo sólido en el lóbulo inferior izquierdo de naturaleza indeterminada, sin variación. Resto del estudio sin nuevos hallazgos.